INFORME DE TC DE TÓRAX

HALLAZGOS:
Árbol traqueobronquial principal permeable. Engrosamiento difuso de los bronquios y algunas imágenes de impactación mucosa distal. Bronquiectasias bilaterales cilíndricas en lóbulos superiores asociadas a disminución de volumen y bandas pleuroparenquimatosas con algunas calcificaciones de aspecto cicatricial. En bases pulmonares se aprecian bronquiolectasias y bronquiectasias, quísticas y cilíndricas, más abundantes hacia la periferia de los lóbulos inferiores. Se asocia tenue vidrio esmerilado y densidades reticulares. No se aprecian focos de condensación ni nódulos sospechosos. Nódulos calcificados bilaterales, benignos. Algunos pequeños nódulos centrolobulillares (p.ej. en segmentos posterior del LSD, medial del LM y língular inferior) y pequeños focos de relleno alveolar periféricos en segmento apicoposterior del LSI, en língula inferior y en segmento basal posterior del lóbulo inferior derecho. Aorta torácica dilatada y con placas ateromatosas calcificadas. Diámetros máximos: 44 mm en aorta ascendente, 32 mm en el arco, 33 mm en aorta torácica descendente proximal. Vasos supraaórticos elongados, con algunas calcificaciones en sus orígenes. Tronco de la arteria pulmonar de calibre normal. Pericardio fino, sin derrame significativo. No se observa derrame pleural. Corazón de tamaño normal, con numerosas calcificaciones coronarias. Linfonodos mediastínicos menores de 10 mm. Esqueleto torácico sin lesiones agresivas evidentes. Foco de enostosis en el 8º arco costal izquierdo.

IMPRESIÓN:
Cambios inflamatorios e imágenes de impactación mucosa de la vía aérea distal. Bronquiectasias bilaterales cilíndricas y quísticas. Nódulos centrolobulillares y pequeños focos de relleno alveolar periféricos de aspecto inflamatorio infeccioso. Densidades en vidrio esmerilado y reticulares periféricas, inespecíficas. Leve dilatación y ateromatosis de la aorta torácica. Ateromatosis coronaria y supra aórtica.